TC de tórax

Hallazgos:
Artefacto de movimiento respiratorio que limita la evaluación de ambas bases pulmonares. Vía aérea central permeable. Tubo traqueal bien posicionado. Sonda enteral cursando por esófago, con extremo distal infradiafragmático. Mejor insuflación pulmonar, en particular se han resuelto las atelectasias de ambas bases pulmonares. Persisten las imágenes de tapones mucosos, particularmente en relación a los segmentos basales del lóbulo inferior izquierdo, donde se asocian a dilatación bronquial por secreciones. Leve enfisema pulmonar centroacinar, sin cambios. También se ha resuelto el derrame pleural bilateral. Corazón aumentado tamaño con crecimiento ventricular izquierdo. Derrame pericárdico leve, de similar cuantía. Grandes vasos mediastínicos de calibre conservado. Aorta torácica elongada. Mínima calcificación de troncos supraaórticos. No se observan linfonodos mediastínicos mayores de 10 mm. Nódulos tiroideos sin cambios. Vía venosa epicutánea derecha, con su extremo distal en vena cava superior. Se ha retirado el catéter venoso yugular derecho. Cambios de aspecto edematoso inflamatorio de la articulación glenohumeral derecha, sin colecciones evidentes. Resto sin cambios.

Impresión diagnóstica:
Resolución del derrame pleural bilateral y de las atelectasias en ambos lóbulos inferiores. Signos de dilatación de VI. Imágenes de impactación mucosa con dilatación bronquial en lóbulo inferior izquierdo. Leve enfisema pulmonar. Mínimo derrame pericárdico. Cambios de aspecto edematoso - inflamatorio en articulación glenohumeral derecha. Eventualmente evaluar en forma dirigida.